TOMOGRAFÍA COMPUTADA DE TÓRAX

HALLAZGOS:
Examen técnicamente adecuado, con buena opacificación de la arteria pulmonar y sus ramas. Persisten defectos de llene de ambas arterias pulmonares de ubicación excéntrica, con extensión a algunas ramas subsegmentarias de predominio en el segmento apical del lóbulo superior derecho. También hay otros pequeños defectos de llene lineales hacia ambos segmentos inferiores, compatibles con trombosis de aspecto crónico. Tronco de la arteria pulmonar de 42 mm de diámetro. Cardiomegalia global. Persiste reflujo del medio de contraste a vena cava inferior y venas hepáticas. Dilatación aneurismática de la aorta ascendente. Resto de los segmentos de la aorta de calibre conservado. Ateromatosis aórtica del arco aórtico y aorta descendente. No se observan linfonodos mediastínicos aumentados de tamaño. Superficies pleurales y pericardio sin alteraciones. Árbol traqueo-bronquial principal permeable. Persiste un tenue vidrio esmerilado parchado bilateral asociado a leve engrosamiento septal, que pueden estar reflejando congestión. Atelectasia basal izquierda sin cambios. Esqueleto torácico sin lesiones traumáticas ni infiltrativas evidentes.

IMPRESIÓN:
Hallazgos compatibles con trombo embolismo pulmonar crónico bilateral. Cardiomegalia global asociado a algunos signos de congestión pulmonar. Signos compatibles con hipertensión pulmonar. Dilatación aneurismática de la aorta ascendente. Atelectasia basal izquierda.